Descripción de hallazgos:
Vía aérea principal permeable, con escasas secreciones que se movilizan tras la tos. Pulmones adecuadamente insuflados. El nódulo sólido del segmento apicoposterior del lóbulo superior izquierdo se encuentra estable en su tamaño, mide 7 mm (imagen 22). No han aparecido nuevos nódulos sospechosos. Superficies pleurales y pericárdicas sin alteraciones. Corazón de tamaño normal. Grandes vasos mediastínicos de calibre y trayecto habitual. Mínima calcificación parietal en el arco aórtico. No se identifican linfonodos mediastínicos aumentados de tamaño. Esqueleto torácico sin lesiones agresivas. Clips quirúrgicos en el lecho vesicular. Opacidad asimétrica en la mama derecha sin variaciones.

Impresión:
Nódulo sólido superior izquierdo, estable, de naturaleza indeterminada. Resto del estudio sin cambios significativos.